INFORME DE TC DE TÓRAX
HALLAZGOS: Tubo traqueal bien situado. Pulmones hipoinsuflados. Derrame pleural bilateral leve a moderado. Condensación basal bilateral en relación al derrame. Grandes vasos de trayecto y calibre conservado. Vía venosa con extremo insinuada en aurícula. Corazón de tamaño normal. Leve cantidad de líquido pericárdico. Linfonodos hiliares y mediastínicos normales. Sonda enteral avanzada hasta el antro gástrico. Líquido perihepático y periesplénico.
IMPRESIÓN: Derrame pleural bilateral. Condensación atelectásica lóbulo inferior asociado al derrame.